Hallazgos:
Árbol tráqueo-bronquial principal permeable. Importante disminución de volumen y opacidad del pulmón izquierdo compatible con atelectasia cicatricial extensa, asociada a espacios aéreos quisticos y bronquiectasias. Desviación de la tráquea y el resto de las estructuras mediastínicas hacia la izquierda El pulmón derecho se observa hiperinsuflado en forma compensatoria, con un engrosamiento insterticial intralobulillar asociado a opacidades en vidrio esmerilado, bronquiectasias de tracción y panal de abejas, con gradiente apicobasal. Atelectasia cicatricial del segmento anterior del lobulo superior derecho. No se observa derrame pleural. No se observa linfonodos mediastínicos aumentados de tamaño. Corazón de tamaño normal.

Impresión:
Fibrosis pulmonar con un patrón compatible con UIP. Atelectasia cicatricial del pulmon izquierdo.